TC de tórax
Hallazgos: Tráquea y bronquios principales permeables. En el parénquima pulmonar se observan nódulos y masas pulmonares. La de mayor tamaño, ubicada en la base pulmonar derecha, mide 11 x 7.4 cm. No se observan signos de compromiso intersticial. En el mediastino los grandes vasos tienen configuración y calibre normal. Corazón de tamaño conservado. En el interior de la aurícula izquierda se observa un trombo de aspecto tumoral que mide 4.5 x 2.1 cm. No se observan linfonodos mediastínicos mayores de 10 mm. En la pared torácica destaca la presencia de una masa en la pared antero superior de 6.9 x 3.9 cm, con líquido y gas en su interior y que extiende hasta la región superior del tórax. En la región axilar y clavicular izquierda se observan adenopatías de hasta 1.3 cm y se observan también nódulos cutáneos mayores de 1 cm y un nódulo en la región clavicular de 3 cm de diámetro, posiblemente también una adenopatía a este nivel. En la región retrocrural se aprecia también un nódulo de aspecto metastásico de 2.5 cm.
Impresión: Nódulos y masas pulmonares compatibles con implantes secundarios. Nódulos cutáneos y masa en la pared anterior del tórax, con aspecto también de implantes secundarios. Adenopatía retrocrural. Trombo tumoral en la aurícula izquierda.